TC de tórax

Hallazgos:
Arbol tráqueo-bronquial principal permeable. Pulmones bien insuflados. No se observa de condensación. Leve enfisema paraseptal y centro lobulillar en ambos lóbulos superiores. No se observan nódulos pulmonares mayores a 2 mm. Superficies pleurales y pericardio sin alteraciones. Corazón de tamaño normal. No se observa linfonodos mediastínicos aumentados de tamaño. No se observan lesiones óseas torácicas destructivas.

Impresión:
Enfisema pulmonar.